TC DE TÓRAX
DESCRIPCIÓN DE HALLAZGOS: Tráquea y bronquios principales permeables, de calibre conservado. Corazón de tamaño normal. No se identifica derrame pericardico. Aorta y ramas supra aórticas principales de calibre normal. No se identifican adenopatías mediastínicas. En el segmento ápico posterior del lóbulo superior izquierdo se identifica áreas de vidrio esmerilado asociado a imágenes densas de aspecto cicatricial. Múltiples pequeños nódulos calcificados distribuidos en forma difusa y bilateral. Pequeñas bandas atelectásicas subsegmentarias bibasales. No se identifica derrame pleural ni neumotórax. Engrosamiento y retracción cutánea en relación a la mama izquierda.
IMPRESIÓN DIAGNÓSTICA: Cáncer de mama operado, sin signos de diseminación macroscópica intratorácica. Las imágenes descritas a nivel apical izquierdo compatible con cambios post radioterapia. Múltiples pequeños nódulos calcificados bilaterales. Finas bandas atelectásicas bibasales.